TC de tórax

Hallazgos:
Ha desaparecido el patrón difuso en “vidrio esmerilado” en ambos pulmones visible en tomografía computada previa. En ambos pulmones han aparecido varias imágenes nodulares, que en su mayoría no sobrepasan los 5-6 mm de diámetro. En el segmento anterior del lóbulo superior izquierdo y en el posterior del lóbulo superior derecho han aparecido dos nódulos de mayor tamaño, de 1.6 y 1 cm de diámetro, el primero de ellos con un tenue halo de atenuación en “vidrio esmerilado”. No se observa linfonodos mediastínicos aumentados de tamaño. Adenopatías axilares bilaterales (no presentes en examen previo). Discreto aumento de tamaño de las cámaras cardíacas. No se observa derrame pleural. No se observa derrame pericárdico.

Impresión:
Adenopatías axilares y nódulos pulmonares bilaterales. Estas imágenes pueden corresponder a manifestación de su enfermedad de base (linfoma). Sin embargo, los nódulos pulmonares de mayor tamaño, particularmente el del lóbulo superior izquierdo con halo en vidrio esmerilado, puede corresponder a proceso infeccioso sobreagregado ¿aspergillosis invasiva?.